Tomografía computada de tórax

Antecedentes:
Cáncer de mama, no se cuenta con exámenes previos.

Hallazgos:
Vía aérea principal permeable. No se observa focos de condensación ni nódulos pulmonares mayores de 5 mm. Tenue opacidad en vidrio esmerilado peribronquiolar apical en el lóbulo superior derecho de 4 mm, inespecífica (imagen 43). Banda parenquimatosa y pequeños nódulos calcificados en el lóbulo inferior derecho, residual, benignos. Atelectasia subsegmentaria lingular. No se observa derrame pleural. Superficie pleural lisa. Grandes vasos mediastínicos de calibre conservado. Calcificaciones parietales aórticas. Corazón aumentado de tamaño, con crecimiento de las aurículas. Calcificaciones en el plano valvular aórtico y en el anillo mitral, así como en el trayecto de las arterias coronarias. No se observa derrame pericárdico. Pequeña hernia hiatal por deslizamiento. Linfonodos mediastínicos de tamaño normal. Esqueleto torácico sin lesiones destructivas. Imagen nodular parcialmente delimitada en la región retroareolar de la mama derecha. Linfonodos axilares derechos levemente aumentados de tamaño hasta 13 mm.

Impresión:
Nódulo retroareolar mamario derecho, de aspecto neoplásico. Pequeñas adenopatías axilares derechas. Ateromatosis aortocoronaria. Cardiomegalia. Pequeña hernia hiatal.